Informe de TC de tórax

Antecedentes:
Neoplasia vesicular. Control. Se compara con tomografía de 14 de noviembre de 2019.

Descripción de hallazgos:
Persisten los numerosos nódulos pulmonares bilaterales sin cambios de morfología ni tamaño al comparar con estudio previo. No han aparecido nuevos nódulos. No se observan focos de condensación. Superficies pleurales normales. Aorta de trayecto y calibre conservado. Arteria pulmonar de calibre normal. Corazón normal. Linfonodos hiliares y mediastínicos de tamaño normal. Esófago sin lesiones. Tiroides aumentada de tamaño y nodular. Estructura ósea sin lesiones destructivas o infiltrativas.

Impresión:
Nódulos pulmonares sin cambios.